TC DE TÓRAX
HALLAZGOS: Aorta torácica de trayecto y calibre conservado. Presenta las siguientes medidas (sin gatillar): Segmento Medida (mm) Anillo valvular aórtico 25 x 19 Porción sinusal 30 x 34 x 35 Unión sinotubular 34 x 28 Aorta ascendente proximal 33 x 38 Aorta ascendente distal 31 x 31 Arco aórtico transverso 31 x 29 Arco aórtico distal 31 x 25 Istmo 27 x 29 Aorta descendente 25 x 28 Arteria vertebral derecha pequeña, que impresiona constitucional. Ateromatosis cálcica de aorta y troncos supraaórticos. Calcificaciones de los velos de la válvula aórtica. El tronco de la arteria pulmonar mide 26 mm. Corazón de tamaño normal. Extensa ateromatosis cálcica de arterias coronarias. Pericardio sin alteraciones. No se observa derrame pleural. Ascenso del hemidiafragma derecho. Árbol traqueo-bronqueal prinicipal permeable. Engrosamiento de la paredes bronquiales y bronquiectasias cilíndricas aisladas en lóbulos superiores. No se observa focos de condensación. Tenue reticulado fino subpleural asociado a escasas bronquiolectasias por tracción en relación a segmentos basales posteriores. Enfisema paraseptal bilateral de predominio de lobulos inferiores. No se observa linfonodos mediastínicos aumentados de tamaño. No se visualiza el lóbulo tiroideo izquierdo, el derecho es heterogéneo, aumentado de tamaño, con algunos nódulos hipodensos. Esqueleto torácico sin lesiones traumáticas ni destructivas evidentes.
IMPRESIÓN DIAGNÓSTICA: Ateromatosis cálcica aorto-coronaria y de troncos supraaórticos. Enfisema pulmonar asociado a algunos elementos de fibrosis. Nódulo tiroideo a derecha.